TOMOGRAFÍA COMPUTADA DE TÓRAX
HALLAZGOS: Árbol traqueo-bronquial principal permeable, con algunas calcificaciones parietales. Opacidades pleuro-apicales en ambos ápices pulmonares, de aspecto secuelar. No se observa imágenes de condensación. Nódulo pulmonar solido ovalado de 5 mm, adyacente a la cisura menor, (serie 1, imagen 159), sin cambios respecto a examen previo. El resto de los nódulos pulmonares, todos menores a 3 mm, no presenta variaciones. No han aparecido nuevos nódulos pulmonares. Opacidades lineales subpleurales en los segmentos basales anteriores de los lóbulos inferiores. Placa pleural calcificada en hemitórax izquierdo, sin cambios significativos. No se observa derrame pleural. Cisura de la vena ácigos, como variante anatómica. Corazón de tamaño normal. Pericardio fino. Grandes vasos mediastínicos de trayecto y calibre conservados. Ateromatosis cálcica aortica. No se observa linfonodos mediastínicos aumentados de tamaño Pequeños nódulos tiroideos bilaterales mayor a izquierda
IMPRESIÓN DIAGNÓSTICA: Nódulos pulmonares bilaterales, estables en número y tamaño Resto sin variaciones.